Hallazgos:
Árbol traqueo-bronquial principal permeable. Atelectasia cicatricial del LSD, asociado a bronquiectasias y pequeñas calcificaciones en su espesor. Opacidad cicatricial apical izquierda asociado a pequeñas bronquiectasias adyacentes. Hiperinsuflacion compensatoria del lóbulo medio, con lesión periférica de bordes irregulares y calcificaciones en su espesor, de aspecto cicatricial ( no presenta cambios con respecto a examen previo). Patrón de atenuación en mosaico con zonas de hipertransparencia y disminución de la vascularización en segmento superior y basal lateral del LID, y segmento apicoposterior y lingular inferior del LSI, compatible con bronquiolitis constrictiva. Múltiples nódulos calcificados bilaterales, de predominio en lóbulos superiores, ninguno mayor de 4 mm. Pequeño engrosamiento calcificado de la pleura mediastínica adyacente a las cavidades izquierdas, inespecífico. Corazón de tamaño normal. Pericardio sin alteraciones. Grandes vasos mediastínicos de trayecto y calibre normales. Calcificaciones parietales aórticas. Esqueleto torácico sin lesiones.

Impresión diagnóstica:
Atelectasias cicatriciales apicales bilaterales, de mayor cuantía a derecha. Múltiples nódulos calcificados bilaterales, de aspecto secuelar. Bronquiolitis constrictiva segmentaria bilateral. Ateromatosis cálcica aortica.